Informe de TC de tórax

Hallazgos:
Árbol traqueo bronquial principal permeable. No se observa imágenes de condensación. Persiste sin variaciones la imagen nodular con broncograma aéreo de 15 mm del segmento apical del LSD (imagen 40, serie 1). Tampoco han variado significativamente las opacidades lineales irregulares y el leve vidrio esmerilado subpleurales apicales del mismo lóbulo. Opacidades en vidrio esmerilado en la región medial del lóbulo inferior derecho en relación a osteofitos de columna vertebral. La mayoría de los nódulos mal definidos centrolobulillares descritos en el examen previo se ha resuelto, persistiendo tenues densidades micronodulares en el segmento superior del lóbulo inferior derecho. Superficies pleurales y pericardio sin alteraciones. Corazón de tamaño normal. Calcificaciones coronarias. Grandes vasos mediastínicos de trayecto y calibre normales. Placas ateromatosas calcificadas en el arco aórtico. No se observa linfonodos mediastínicos aumentados de tamaño. Esqueleto óseo torácico sin evidencias de lesiones traumáticas ni destructivas. Cálculos calcificados en el riñón izquierdo, el mayor de 7 mm.

Impresión:
Control de nódulo pulmonar apical derecho conocido sin cambios desde Septiembre del 2016. Resolución parcial de los nódulos pulmonares peribronquiales descritos previamente. Ateromatosis aortocoronaria. Nefrolitiasis izquierda.